TC de tórax

Hallazgos:
Densidades reticulares intralobulillares en ambos pulmones, asociadas a bronquiolectasias por tracción , sin panal. No se observa progresión del compromiso en comparación con examen del 9.04.09. El único cambio que se advierte es la aparición de una opacidad focal de aproximadamente 10 mm en el segmento apical del lobulo superior izquierdo, que puede corresponder a un foco inflamatorio infeccioso. Pequeño nódulo calcificado en el lóbulo superior izquierdo. El árbol tráqueo bronquial principal se observa permeable. Linfondos mediastínicos para traqueales y aorto pulmonares sin variaciones. Las estructuras vasculares mediastínicas no presentan alteraciones significativas. Arteria pulmonar de calibre dentro de rangos normales. No observo derrame pleural. No observo derrame pericárdico. No se observa dilatación del esófago.